Informe de TC de tórax

Descripción de hallazgos:
Se obtiene contraste adecuado de la arteria pulmonar y sus ramas. No se observa artefactos de movimiento. El tronco de la arteria pulmonar se observa dilatado (3,3 cm). Se observa defecto de llene compatibles con trombos en arterias centrales y segmentarias en ambos pulmones. La arteria interlobar derecha presenta oclusión completa. Aumento de tamaño del ventrículo derecho, con relación VD/VI de 1,5. Derrame pericardico laminar. Dilatación varicosa de varias ramas arteriales periféricas. Septos interlobulillares engrosados en el lobulo superior derecho. Árbol tráqueo-bronquial principal permeable. Nódulo de 4mm en segmento posterior del lobulo superior derecho. Nódulo de 8 mm en segmento lateral del lobulo medio. No se observa derrame pleural. No se observa linfonodos mediastínicos aumentados de tamaño.

Impresión:
Tromboembolismo central y periférico, con signos de sobrecarga ventricular derecha. La dilatacion varicosa de ramas arteriales segmentarias puede constituir un signo de hipertensión pulmonar.